TC de tórax
Descripción de hallazgos: Vía aérea principal permeable. No se observa focos de condensación. Opacidades en vidrio esmerilado en el segmento apical del LSD. Bronquiolectasias aisladas periféricas en el LSD y LM. Derrame pleural bilateral leve a derecha y moderado a izquierda, que determina atelectasia parcial de los lóbulos inferiores. Grandes vasos mediastínicos de calibre normal, con finas calcificaciones parietales aórticas. Corazón de tamaño conservado. Leve derrame pericárdico. Linfonodos mediastínicos de tamaño normal. Alambres de esternotomía continuos. No se observan lesiones óseas traumáticas ni destructivas. Pequeña calcificación en el cuello vesicular, que puede corresponder a cálculo.
Impresión diagnóstica: Tenue vidrio esmerilado en el LSD, que pudiera ser de origen inflamatorio. Derrame pleural bilateral mayor a izquierda. Derrame pericárdico leve.